TC de tórax
Hallazgos: Árbol Traqueo-bronquial principal permeable. No se observan imágenes de condensación. Numerosos pequeños nódulos sólidos localizados en lóbulo superior izquierdo (imagen 73), segmento superior del lóbulo inferior derecho (imágenes 125,135 y 167), lóbulo medio (imágenes 123,137 y 186) y segmento basal posterior del lóbulo inferior izquierdo (imagen 234 y 256). Los de mayor tamaño miden hasta 6mm (LID 167 y LII 256). Si bien estudio actual no muestra variabilidad significativa del tamaño con respecto a estudio de junio de 2016 considerando distinto grosor de corte en la adquisición, todos estos nódulos eran ya visibles. Pequeños nódulos de hasta 3 mm paracisurales y subpleurales de morfología poligonal a derecha (imagen 105 y147) e izquierda (imagen 66 y 132), con el aspecto del linfonodos intrapulmonares. No han aparecido nuevos nódulos pulmonares. Finas atelectasias bibasales. Grandes vasos mediastínicos de calibre y trayecto conservados. No se observa derrame pleural. Pericardio sin alteraciones. Corazón de tamaño normal. No se identifican linfonodos mediastínicos aumentado de tamaño. Esqueleto torácico sin lesiones de aspecto infiltrativo ni destructivo evidentes. Cambios degenerativos en columna dorsal. En segmentos visibles del abdomen se identifica una lesión hepática de 13 mm con densidad cercana al agua (5 UH ), con el aspecto de un quiste.
Impresión: Control de nódulos pulmonares bilaterales, estables en número y aparentemente en tamaño. No han aparecido nuevos nódulos pulmonares.